Hallazgos:
Los pequeños nódulos visualizados en estudios previos no presentan variaciones. No han aparecido otros nódulos. No se observan focos de condensación ni derrame pleural. Grandes vasos de calibre conservado. Arteria subclavia derecha aberrante como variante normal. Ateromatosis aórtica y de arterias coronarias. Corazón de tamaño conservado. Linfonodos hiliares mediastínicos de tamaño normal. Glándulas suprarrenales sin alteraciones.

Impresión:
Pequeños nódulos pulmonares sin cambios al comparar con estudios previos. Ateromatosis aórtica.